Tomografía computada de tórax
Descripción de hallazgos: Árbol tráqueo-bronquial principal permeable. Grandes vasos mediastínicos de trayecto y calibre normal. Calcificaciones parietales en aorta, arterias coronarias y troncos supraaorticos. Pulmones bien insuflados, con imágenes de enfisema centrolobulillar en los lóbulos superiores. Nódulo sólido de de 9mm en el segmento apicoposterior del LSI sin variaciones significativas en relación a estudio previo. Se observan dos nódulos sólidos de 2mm en el segmento posterior del LSD sin variaciones con estudio previo. No se observa linfonodos mediastínicos, axilares ni hiliares aumentados de tamaño. No se observa derrame pleural. Corazón de tamaño normal.
Impresión: Nódulo pulmonar izquierdo sin variaciones con respecto a estudio previo.